Informe de TC de tórax

Hallazgos:
Examen técnicamente adecuado, con buena opacificación de la arteria pulmonar y sus ramas. No se observan defectos de llene en el árbol arterial pulmonar compatibles con trombos. Tronco de la arteria pulmonar de 30 mm de diámetro. Cámaras cardiacas de tamaño conservado, con relación VD/VI < 1. Aorta de diámetro normal, con placas ateromatosas calcificadas marginales. No se observan linfonodos mediastínicos aumentados de tamaño. Superficies pleurales y pericardio sin alteraciones. Árbol traqueo-bronquial principal permeable. Pulmones adecuadamente insuflados, sin imágenes de condensación ni nódulos. Tenue reticulado y vidrio esmerilado sub pleural bilateral. Signos degenerativos de la columna dorsal, con osteofitos marginales.

Impresión:
Examen sin evidencias de tromboembolismo pulmonar. Aumento de calibre de la arteria pulmonar. Ateromatosis de la aorta y coronaria.